TC de tórax

Hallazgos:
Árbol traqueo bronquial principal permeable. Secreciones a nivel de la tráquea. No se observan imágenes de condensación ni nódulos sospechosos. Granuloma calcificado basal derecho, benigno. Atelectasias subsegmentarias basal derecha y lingular. Quiste enfisematoso basal izquierdo, aislado. No se observa derrame pleural ni pericárdico. Corazón y grandes vasos sin variaciones, con dilatación focal del arco aórtico que presenta un diámetro de 40 mm, sin cambios respecto a examen previo. Ateromatosis aorto-coronaria. Resto del examen sin variaciones.

Impresión:
Examen sin evidencias de diseminación intratorácica.